INFORME DE TC DE TÓRAX
HALLAZGOS: Examen técnicamente adecuado, con buena opacificación de la arteria pulmonar y sus ramas. No se observan defectos de llene en el árbol arterial pulmonar compatibles con trombos. Tronco de la arteria pulmonar de 23 mm de diámetro. Cámaras cardiacas de tamaño conservado, con relación VD/VI < 1. Artefacto metálico en relación a ventrículo izquierdo, que corresponde a clips quirúrgicos. Signos de bypass coronario y stent en coronaria derecha. Calcificaciones en plano valvular aórtico.. Grandes vasos mediastínicos de calibre y trayecto conservado. Placas calcificadas de pared aórtica, suturas metálicas de esternorrafia en línea media, continuas. Linfonodos subcarinales y para-traqueales inferiores derechas y para-aórticas levemente aumentados de tamaño, sin cambios. Suturas metalicas de esternotomía continuas, en línea media. Superficies pleurales y pericardio sin alteraciones. Árbol tráqueo bronquial principal permeable. Engrosamiento bronquial bilateral, Extenso enfisema centrolobulillar y paraseptal bilateral, con algún predominio en lóbulo superior y algunas bulas apicales de hasta 20 mm. Opacidades en vidrio esmerilado bilateral, principalmente en las regiones basales posteriores, mayor a derecha, asociado a áreas de ocupación del espacio aéreo en língula y segmento basal antero medial del LII, los cuales se encuentran de mayor tamaño, y en el segmento anterior del LSD. Atelectasias subsegmentarias bibasales. Como hallazgo incidental se observa colelitiasis.Imágenes nodulares en ambos riñones, podrían corresponder a quistes.
IMPRESIÓN: Examen sin evidencias de tromboembolismo pulmonar. Opacidades en vidrio esmerilado y focos de ocupación del espacio aéreo, de mayor tamaño que en examen previo, sugerentes de etiología inflamatoria infecciosa. Extenso enfisema pulmonar. Colelitiasis.Nódulos renales, podrían corresponder a quistes.